TC de tórax
Descripción de hallazgos: Árbol traqueobronquial principal permeable. Múltiples opacidades en vidrio esmerilado y algunos focos de condensación de distribución periférica y algunos de morfología algo redondeada, asociado a áreas con engrosamiento septal con apariencia de empedrado, que comprometen todos los lóbulos pulmonares, de predominio en lóbulos inferiores. Atelectasias subsegmentarias bibasales. Superficie pleural y pericardio sin alteraciones. Corazón de tamaño normal. Grandes vasos mediastínicos de trayecto y calibre normal. Ateromatosis aórtica y de vasos supraaórticos. No se identifican linfonodos mediastínicos mayores de 10 mm. No se observan lesiones óseas de aspecto agresivo. Pequeña hernia hiatal con ascenso del fondo gástrico. En los segmentos visibles del abdomen se dilatación de vía biliar de hasta 11 mm, sin factor obstructivo evidente y un nódulo suprarrenal izquierdo de 9 mm y 38 UH.
Impresión: Neumonía multifocal con patrón sugerente COVID-19. Hernia hiatal. Dilatación de vía biliar sin factor obstructivo evidente. Nódulo suprarrenal izquierdo de naturaleza indeterminada.